TOMOGRAFÍA COMPUTADA DE TÓRAX
HALLAZGOS: Árbol traqueo-bronquial principal permeable. Atelectasias pasivas bibasales. Moderado derrame pleural derecho y leve a izquierda. No se observa derrame pericárdico. Corazón de tamaño levemente aumentado a expensas del VI, mide 54 mm de diámetro. Grandes vasos mediastínicos de trayecto y calibre normales. Pequeñas placas cálcicas en el arco aórtico. Catéter venoso yugular derecho con extremo distal en vena cava superior. No se observan adenopatías mediastínicas. Esqueleto torácico sin lesiones traumáticas ni destructivas. Nódulo tiroideo izquierdo hipodenso de 11 mm. Sonda enteral visible hasta estómago.
IMPRESIÓN: Moderado derrame pleural derecho y leve izquierdo, atelectasias pasivas basales. Cardiomegalia leve. Nódulo tiroideo izquierdo.